TOMOGRAFÍA COMPUTADA DE TÓRAX
DESCRIPCIÓN DE HALLAZGOS: Árbol tráqueo-bronquial principal permeable. Pulmones adecuadamente insuflados, sin imágenes de condensación ni nódulos sospechosos. Bandas parenquimatosas subpleurales bibasales. Escaso enfisema paraseptal apical posterior derecho. Superficies pleurales y pericardio sin alteraciones. No se observa derrame pleural. Corazón de tamaño normal. Grandes vasos mediastínicos de trayecto y calibre normales. Ateromatosis aortocoronaria. No se observan linfonodos mediastínicos aumentados de tamaño. No se observan lesiones traumáticas ni destructivas en el esqueleto torácico.
IMPRESIÓN: Escasas bandas parenquimatosas subpleurales bibasales. Leve enfisema paraseptal apical posterior derecho.